TOMOGRAFÍA COMPUTADA DE TÓRAX
HALLAZGOS: Árbol tráqueo-bronquial principal permeable. Opacidades en vidrio esmerilado bilaterales difusas, y áreas de atrapamiento aéreo en LID, lo que determina un patrón en mosaico. Se asocian bronquiolectasias por tracción y densidades reticulares periféricas. La distribución de la fibrosis en parcheada y hay relativo respeto de los senos costofrénicos. No hay nódulos sospechosos. Grandes vasos mediastínicos de trayecto normal. Arteria pulmonar prominente, mide hasta 37 mm. Escasa placas de ateroma calcificadas aórtica y coronarias. No se observa derrame pleural ni neumotórax. No se observa linfonodos mediastínicos aumentados de tamaño. Linfonodos axilares aumentados de tamaño, mayor a izquierda. Corazón de tamaño normal.
IMPRESIÓN DIAGNÓSTICA: Enfermedad pulmonar intersticial inconsistente con UIP. La distribución de los hallazgos y signos de atrapamiento aéreo sugieren una neumonitis por hipersensibilidad. Aumento de calibre de la arteria pulmonar sospechoso de hipertensión pulmonar. Adenopatías axilares de mayor tamaño a izquierda.